Informe de TC de tórax

Descripción de hallazgos:
Árbol tráqueo bronquial principal permeable. No se observan focos de condensación. Opacidades nodulares en el segmento anterior del lóbulo superior izquierdo, de 4 mm sin cambios respecto a estudio previo (Imagen 66) y en segmento superior del lóbulo inferior derecho de 3 mm, sin variación respecto a estudio previo (Imagen 69). Nódulo de 2 mm en segmento anterior del lóbulo superior derecho que corresponde a impactación mucosa bronquial (imagen 66). Pequeña atelectasia subsegmentarria de la língula. No se observa derrame pleural ni neumotórax. Grandes vasos mediastínicos de trayecto y calibre conservados. Placas ateromatosas calcificadas aorto-coronarias y de vasos supraaórticos. Corazón de tamaño normal. Linfonodos mediastínicos de tamaño normal. Catéter de quimioterapia subcutáneo subclavio izquierdo, con extremo distal en vena cava superior. Esqueleto torácico sin lesiones traumáticas o destructivas evidentes.

Impresión:
Examen sin cambios significativos al comparar con estudios previos. Ateromatosis aórtica.